DESCRIPCIÓN DE HALLAZGOS: Árbol tráqueo-bronquial principal permeable. Aorta elongada, con múltiples placas cálcicas parietales. La raiz aortica mide: 2,9 cm el annulus, 4 cm la porcion sinusal y 3,3 cm la union sinotubular. Aneurisma de aorta ascendente alcanzado un diámetro máximo de 66 mm a nivel del tercio medio. Amplio contacto de la aorta ascendente con el esternon, a nivel de los tres primeros alambres de esternotomia. Aorta descentente tortuosa, mide 3 cm, dilatación fusiforme de su tercio distal hasta 4 cm. Válvula aórtica protésica. Calcificaciones coronarias. Pulmones bien insuflados, sin imágenes de condensación. Nódulos pulmonares calcificados de aspecto benigno. Banda atelectásica basal derecha. No se observa derrame pleural. No se observa linfonodos mediastínicos aumentados de tamaño. Corazón de tamaño normal. Cambios degenerativos en columna dorsal.
IMPRESIÓN DIAGNÓSTICA: Aneurisma de aorta ascendente con un diámetro máximo de 66 mm.